INFORME DE TC DE TÓRAX

HALLAZGOS:
Catéter venoso subclavio derecho con extremo distal en vena cava superior. Tráquea y bronquios principales permeables. No se observa foco de consolidación pulmonar. Nódulo solido de aproximadamente 7 mm en segmento ápico-posterior del lóbulo superior izquierdo, no presente en estudio previo. (Imagen 93). Banda atelectásica en relación a cisura mayor izquierda. Superficie pleural y pericárdica de aspecto normal. Grandes vasos mediastínicos de grosor y trayecto normales. Catéter venoso subclavio derecho con extremo distal en vena cava superior. Corazón de tamaño normal. No se observan linfonodos aumentados de tamaño. Se observan focos escleróticos en algunos cuerpos vertebrales dorsales que impresionan respetar la cortical ósea y que no determinan un aumento de volumen de partes blandas adyacentes. Pequeña hernia hiatal.

IMPRESIÓN:
Nódulo pulmonar en LSI, no visible en estudio previo. Focos escleróticos focales en columna dorsal.